Tomografía computada de tórax
Hallazgos: Vía aérea principal permeable. Leve engrosamiento bilateral de las paredes bronquiales. No se observan focos de condensación ni nódulos pulmonares sospechosos. Persisten tenues opacidades en vidrio esmerilado pulmonares derechas y algunos focos de engrosamiento pleural, especialmente en los lóbulos superiores, sin cambios significativos. No se observa derrame pleural. Grandes vasos del mediastino permeables, con algunas calcificaciones parietales aórticas. Corazón de tamaño conservado. Calcificaciones coronarias y en plano valvular aórtico. Linfonodos mediastínicos paratraqueales superiores e inferiores izquierdos, de hasta 10 mm, sin cambios significativos. Aumento de tamaño de la glándula tiroides, con algunas imágenes hipodensas en el parénquima. Reservorio subcutáneo pectoral izquierdo, con catéter con extremo en vena cava superior. Esqueleto torácico sin lesiones sustitutivas.
Impresión: Examen sin cambios respecto a estudio previo.